Hallazgos: Se obtiene contraste adecuado de la arteria pulmonar y sus ramas. El tronco de la arteria pulmonar se observa de calibre normal. No se observa defectos de llene sugerentes de trombos. Cámaras cardíacas de tamaño normal. Relación ventrículo derecho-ventrículo izquierdo menor a 1. Arbol traqueobronquial principal permeable. Insuflacion pulmonar adecuada.
Impresión diagnóstica: Examen negativo para tromboembolismo pulmonar.